Informe de TC de tórax

Hallazgos:
Tráquea y bronquios centrales permeables, secreciones de aspecto espumoso ocupando parcialmente el lúmen del bronquio fuente izquierdo. No observo bronquiectasias. No hay signos de compromiso pulmonar intersticial. Los diminutos nódulos sub pleurales permanecen sin cambios, no se han agregado nuevos nódulos. Fenómenos hipo ventilatorios en las bases pulmonares. Aorta y arteria pulmonar de calibre conservado. Placa ateromatosa ulcerada en el arco aórtico. Signos de esteatosis hepática. Persisten lesiones óseas escleróticas en la clavícula derecha, vertebrales y costales, sin variación respecto a estudio previo.

Impresión:
Control de neoplasia de próstata. Pequeños nódulos subpleurales sin variación. Placa de alto riesgo en el arco aórtico. Lesiones óseas escleróticas en la clavícula derecha, vertebrales y costales, sin variación.